TOMOGRAFÍA COMPUTADA DE TÓRAX

DESCRIPCIÓN DE HALLAZGOS:
Focos de condensación de predominio basal, periféricas y peribroncovasculares bilaterales. Se asocian a áreas de retículo y vidrio esmerilado con escasas bronquiolectasias por tracción, sin panal. Se observa respeto subpleural y patrón perilobulillar en algunas zonas. No se observa derrame pleural. El tronco de la arteria pulmonar se observa levemente dilatado. Corazón de tamaño normal. No se identifica derrame pleural ni pericárdico. Adenopatía mediastínica anterior y pericardíaca izquierda y algunos subcarinales, la mayor mide 18 mm de diámetro menor. Adenopatías en ligamento gastrohepático y periesplénicas. Signos de daño hepático crónico. Colecistolitiasis.

IMPRESIÓN:
Los hallazgos sugieren Neumonia organizada asociada a NSIP. Considerar en el diagnóstico diferenciale toxicidad a drogas y enf pulmonar asociada a colagenopatía vs forma idiopática. Adenopatías mediastínicas y abdominales, de origen indeterminado. Signos de daño hepático crónico. Colecistolitiasis.